Tomografía computada de tórax
Hallazgos: Árbol traqueo-bronquial principal permeable. Leve engrosamiento bronquial. No se observan focos de condensación ni nódulos pulmonares. Atelectasias subsegmentarias basales bilaterales. Superficies pleurales y pericardio sin alteraciones. No se observa derrame pleural. Corazón de tamaño normal. Grandes vasos mediastínicos y troncos supraaórticos de calibre y trayecto normales. No se observa adenopatias hiliares ni mediastinicas. Ascitis moderada. Esplenomegalia.
Impresión diagnóstica: Examen sin evidencias de diseminación intratorácica. Atelectasia parcial del segmento medial del lóbulo medio. Atelectasias subsegmentarias basales izquierdas.